HALLAZGOS:
Tráquea permeable. Bronquio traqueal derecho, dirigido al segmento apical del lóbulo superior. Ascenso del hemidiafragma derecho. Signos de lobectomía inferior derecha. No se observa focos de condensación. Mínimo enfisema paraseptal en lóbulos superiores. Opacidades lineales e irregulares en la región central del lóbulo superior derecho, asociado a signos de disminución de volumen, de aspecto residual. Opacidad nodular en vidrio esmerilado de 16 mm en el segmento posterior del lóbulo superior derecho y otra imagen de similares características de 8 mm en el segmento apicoposterior del lóbulo superior izquierdo. No se observa derrame pleural. Grandes vasos mediastínicos permeables. El tronco de la arteria pulmonar mide 31 mm. Calcificaciones parietales aórticas y en troncos supraaórticos. Corazón de tamaño normal. Linfonodos mediastínicos de tamaño normal. Material de sutura en la región hiliar derecha. Nódulo mediastínico anterior de bordes bien definidos, que mide 33 mm en su diámetro mayor, con densidad de aproximadamente 13 UH, que no realza significativamente tras la administración de medio de contraste. No se observa alteraciones del tejido circundante. Esqueleto torácico sin lesiones destructivas.

IMPRESIÓN DIAGNÓSTICA:
Lesión quística del mediastino anterior, pudiera ser de origen tímico. Nódulos en vidrio esmerilado pulmonares bilaterales. Se sugiere controlar en tres meses. Dilatación del tronco de la arteria pulmonar.